Antecedentes:
Compresión extrínseca de la vía aérea, neumonía aspirativa.

Hallazgos:
Artefacto por movimiento respiratorio, que disminuye la calidad de imagen. Tráquea y bronquios principales permeables, con abundantes secreciones en la tráquea distal y segmento proximal del bronquio fuente derecho. Focos de condensación peribroncovasculares en los segmentos anterior y posterior del lóbulo superior derecho, lateral del lóbulo medio, apicoposterior y lingular del lóbulo superior izquierdo. Atelectasia parcial de los lóbulos inferiores. Imagen quística aérea de 13 mm en el espesor de la atelectasia basal derecha. Leve derrame pleural bilateral. Dilatación de la aorta ascendente, mide 46 mm, con calcificaciones parietales así como en los troncos supraaórticos. El tronco de la arteria pulmonar mide 34 mm. Corazón levemente aumentado tamaño. Calcificaciones extensas en arterias coronarias. Leve derrame pericárdico. No se observan adenopatías. Algunos linfonodos hiliares derechos calcificados. Hernia hiatal por deslizamiento. Sonda enteral avanzada a estómago. Nódulo con densidad de tejido adiposo en el espesor de uno de los músculos del manguito rotador derecho, de aproximadamente 47 mm. No se observa lesiones óseas infiltrativas.

Impresión diagnóstica:
Hallazgos compatibles con neumonía multifocal, con signos de obstrucción por secreciones del bronquio fuente derecho. Leve derrame pleural bilateral. Imagen cistoídea en el lóbulo inferior derecho, inespecífica. Ateromatosis aortocoronaria. Dilatación del tronco pulmonar y de la raíz aórtica. Lesión de estirpe lipomatosa muscular escapular derecha, posiblemente lipoma.